TC de tórax
Descripción de hallazgos: Árbol traqueo-bronquial principal permeable, con algunas secreciones traqueales no obstructivas. No se observa focos de condensación. Nódulo sólido del segmento apical del LSD de 3 mm (imagen 75), sin cambios. Han aparecido varios nódulos pulmonares sólidos derechos de hasta 4 mm de distribución aleatoria. Nódulo subsólido de 6 mm en el segmento basal posterior del LII (imagen 197), no estaba presente en examen anterior. Mínimo enfisema paraseptal. Superficies pleurales y pericardio sin alteraciones. Aumento de tamaño de las adenopatías descritas en exámenes anteriores, por ejemplo adenopatía yugular izquierda de hasta 8 mm (no estaba presente), adenopatía supraclavicular izquierda mide 23 mm (previamente 16mm), la adenopatía paraaórtica mide 21 mm (previamente 16mm), conglomerado subcarinal mide 21 mm de espesor (previamente 15 mm), retrocrurales de hasta 12 mm (previamente 5mm) y pared interna izquierda de 13 mm (previo 10 mm). Corazón de tamaño normal. Disminución de calibre de la vena subclavia izquierda. Restantes vasos mediastínicos de calibre y trayecto conservado. Catéter de reservorio pectoral izquierdo con extremo distal en vena cava superior. No se identifica lesiones óseas destructivas en el esqueleto torácico. Atrofia de los músculos de la cintura escapular izquierda.
Impresión: Aumento de tamaño y número de las adenopatías mediastínicas, cervicales inferiores y supraclaviculares izquierdas, junto con la aparición de varios nódulos pulmonares bilaterales, lo que sugiere progresión de la enfermedad metastásica. Signos de trombosis venosa crónica subclavia izquierda.